TC de tórax
Descripción de hallazgos: Árbol tráqueo-bronquial principal permeable. No se observa linfonodos mediastínicos aumentados de tamaño. Derrame pleural bilateral y atelectasias bibasales . Corazón de tamaño normal. La anastomosis de la vena cava inferior se observa disminuida de calibre inmediatamente distal a la aurícula derecha, el lúmen a este nivel es de 4 mm. de diámetro. La vena hepáticas derecha y en forma parcial la media demuestran ocupación por trombo que tiene la misma densidad de lo visible en la vena cava. La vena cava intra-abdominal tiene un diámetro de 3 cm. distal al hígado. Colección liquida relativamente hiperdensa en torno a sitio de anastomosis VCI. Vena cava superior de calibre normal, permeable. Arteria pulmonar permeable y con calibre normal. Aorta de calibre normal. Leve derrame pericárdico. Líquido libre intra-abdominal perihepático, periesplénico e interasas. Hígado de tamaño normal, com uma pequena lesión hipodensa de 6 mm que puede corresponder a un quiste. Edema periportal. Electrodos de estimulación epicárdicos Alambres de cerclaje esternal
Impresión diagnóstica: Estenosis significativa de la anastomosis de la vena cava inferior. Trombosis de venas hepáticas. Derrame pleural y atelectasias bibasales. Derrame pericárdico de escasa cuantía. Ascitis.